TC de tórax

Hallazgos:
Árbol traqueobronquial permeable, con algunas lesiones en tráquea. Tubo endotraqueal ubicado a 14 mm de la carina, en situación baja. Catéteres venosos centrales derecho e izquierdo con extremo distal en vena cava superior. Ha disminuido el derrame pleural, actualmente mínimo derrame pleural bilateral. Atelectasia completa del lóbulo inferior izquierdo y parcial del lóbulo superior izquierda, sin cambios. Se hace más evidente atelectasia del segmento basal posterior y basal lateral del lóbulo inferior derecho. No se observa neumotórax ni derrame pericárdico. Persiste falta de representación de la vena yugular interna izquierda. Fracturas costales sin cambios. Aumento de atenuación de las partes blandas supraclaviculares derechas, sin cambios. Resto examen sin cambios significativos.

Impresión:
Mínimo derrame pleural bilateral, de menor cuantía en comparación a estudio previo. Atelectasia completa del lóbulo inferior izquierdo y parcial de los lóbulos superior izquierdo e inferior derecho, sin cambios.